HALLAZGOS:
Árbol tráqueo-bronquial principal permeable. Engrosamiento de las paredes bronquiales. Escasas imágenes de enfisema. No se observa imágenes de condensación Lesión sólida en el segmento basal lateral del lóbulo inferior izquierdo, de morfología triangular, mide 35 mm en su diámetro mayor, de bordes espiculados y levemente retractil. Se apoya sobre la superficie pleural y diafragmática sin evidentes signos de invasión. Pequeñas opacidades peribronquiales en el lóbulo superior derecho, distribución parcheada, de aspecto inflamatorio. No se observan otros nódulos sopechosos. Algunas pequeñas bronquiectasias aisladas Pleura sin alteraciones. Corazón de tamaño normal. Pericardio sin alteraciones. Grandes vasos mediastínicos de trayecto y calibre normal. Algunas calcificaciones de arco aórtico y subclavia izquierda. No se observa linfonodos mediastínicos aumentados de tamaño. Esqueleto óseo sin lesiones infiltrativas. Colelitiasis.

IMPRESIÓN:
Opacidades peribronquiales en el lóbulo superior derecho aspecto inflamatorio. Lesión masiforme pulmonar en el lóbulo inferior izquierdo que puede corresponder a una lesión neoplásica. Se sugiere controlar en 4 semanas para descartar que corresponda a una lesión inflamatoria.